INFORME DE TC DE TÓRAX

DESCRIPCIÓN DE HALLAZGOS:
Vía aérea central principal permeable. No se identifican imágenes de condensación, Dos pequeños nódulos sólidos de 2 y 3 mm en el segmento posterior del lóbulo superior derecho, que ya eran visibles en estudio previo. Grandes vasos mediastínicos de calibre y trayecto normales. Corazón de tamaño normal. Superficies pleurales y pericardio sin alteraciones. No identifico linfonodos axilares ni mediastínicos mayores de 10mm. Lesión de partes blandas en mediastino anterior, de morfología piramidal, contornos definidos y que no distiende las superficies pleurales, presenta realce con el uso de contraste y al comparar con estudio previo es de significativo menor tamaño. Actualmente mide 27 x 35 mm en sus ejes axiales principales. En este control la lesión descrita no muestra calcificaciones, contornos nodulares ni efecto de masa categórico. Esqueleto torácico sin lesiones agresivas evidentes. Reservorio de quimioterapia en región pectoral derecha. Extremo distal del catéter en vena cava superior.

IMPRESIÓN:
Lesión en mediastino anterior, de significativo menor tamaño respecto estudio previo. Dado los antecedentes puede corresponder a hiperplasia tímica. Pequeños nódulos pulmonares, indeterminados.